Descripción de hallazgos:
Se obtiene contraste adecuado de la arteria pulmonar hasta ramas segmentarias. Tronco de la arteria pulmonar de calibre normal. No se identifican defectos de llene sugerentes de trombo. Marcada diminución de calibre y número de estructuras vasculares en LII. Relación VD/VI mayor a 1. Pared del ventrículo derecho de grosor normal.. No se observa derrame pericárdico. Bandas lineales de aspecto cicatricial en ambos lóbulos inferiores. Tráquea y bronquios principales permeables. Aorta de calibre normal con escasas placas calcificadas en su pared. Vasos supraaórticos permeables. No se observa linfonodos mediastínicos aumentados de tamaño. Los pequeños nódulos de los lóbulos superiores (imagen 135 LSD e imagen 123 LSI) no presentan cambios. El nódulo del LM ha desaparecido. Nódulo en vidrio esmerilado en el segmento superior del lóbulo inferior derecho de 5 mm (imagen 155) sin cambios.

Impresión diagnóstica:
Sin evidencia de tromboembolia pulmonar. Lesiones de aspecto residual en lóbulos inferiores Discreto crecimiento del VD. Pequeños nodulos pulmonares estables en tamaño.